Tomografía computada de tórax
Hallazgos: Árbol traqueo-bronquial principal permeable. Leve engrosamiento difuso de las paredes bronquiales. Pulmones adecuadamente insuflados, sin imágenes de condensación ni nódulos sospechosos. Enfisema pulmonar paraseptal y centrolobulillar moderado. Pequeñas atelectasias bibasales. Derrame pleural laminar bilateral. Corazón de tamaño normal. Leve derrame pericárdico. Grandes vasos mediastínicos de trayecto y calibre normales. No se observa linfonodos mediastínicos aumentados de tamaño. No se observa adenopatías axilares. Esqueleto torácico sin lesiones traumáticas ni infiltrativas evidentes.
Impresión: Derrame pleural laminar bilateral y leve derrame pericárdico. Enfisema pulmonar.